Descripción de hallazgos:
Árbol traqueobronquial principal permeable. No se observan imágenes de condensación ni nódulos sospechosos. Superficies pleurales y pericardio sin alteraciones. No se observa derrame pleural. Grandes vasos mediastínicos de calibre trayecto normales; en particular, la aorta torácica y la arteria pulmonar no muestran segmentos dilatados ni estenóticos, tampoco se observa trombos, flap de disección ni cambios inflamatorios perivasculares. Corazón de tamaño normal. No se observan linfonodos mediastínicos ni hiliares aumentados tamaño. No se aprecian lesiones traumáticas ni destructivas del esqueleto torácico.

Impresión diagnóstica:
Examen sin hallazgos patológicos.